TC de tórax
Descripción de hallazgos: Vía aérea principal permeable. No se identifican focos de condensación. No hay signos de derrame pleural ni pericárdico. Corazón de tamaño normal. Grandes vasos del mediastino de calibre conservado. Linfonodos mediastínicos de tamaño normal. Esqueleto torácico sin lesiones infiltrativas.
Impresión: Examen sin hallazgos significativos.